Informe de TC de tórax
Descripción de hallazgos: Árbol traqueo bronquial principal permeable. Pulmones sin imágenes de condensación ni nódulos sospechosos. Pequeño nódulo calcificado de 2 mm en el lóbulo inferior izquierdo, benigno. Mínimo enfisema paraseptal en los lóbulos superiores. Superficies pleurales y pericardio sin alteraciones. Corazón de tamaño normal. Ateromatosis cálcica de arterias coronarias. Grandes vasos mediastínicos de trayecto y calibre normales. Ateromatosis cálcica de la aorta y troncos supraaórticos. No se observan adenopatías mediastínicas. Esqueleto torácico sin lesiones traumáticas ni destructivas.
Impresión: Examen sin evidencia de diseminación torácica. Mínimo enfisema pulmonar. Ateromatosis aortocoronaria y troncos supraaórticos.